Informe de TC de tórax
Hallazgos: Se obtiene contraste adecuado de la arteria pulmonar y sus ramas. El tronco de la arteria pulmonar se observa de calibre normal. No se observa defectos de llene sugerente de trombos. Cámara cardíaca de tamaño normal. No se observa neumotórax ni derrame pleural. No se observa foco de condensación.
Impresión diagnóstica: Examen negativo para tromboembolia pulmonar.